TC DE TÓRAX

HALLAZGOS:
Examen técnicamente adecuado, con buena opacificación de la arteria pulmonar y sus ramas. No se observan defectos de llene en el árbol arterial pulmonar compatibles con trombos. Tronco de la arteria pulmonar de 22 mm de diámetro. Cámaras cardiacas de tamaño conservado, con relación VD/VI < 1. Ateromatosis coronaria. Grandes vasos mediastínicos sin alteraciones. Aorta torácica de calibre y trayecto conservados en todos sus segmentos, sin imágenes de disección, con ateromatosis. No se observan linfonodos mediastínicos aumentados de tamaño. Superficies pleurales y pericardio sin alteraciones. Árbol traqueo-bronquial principal permeable. Han aparecido tenues áreas de vidrio esmerilado en ambos lóbulos inferiores cercanas al diafragm, probablemene fenómeno hipoventilatorio. No se identifican imágenes de condensación ni nódulos. Esqueleto torácico sin lesiones de aspecto agresivo. Resto estudio sin variaciones.

IMPRESIÓN:
Examen sin evidencias de tromboembolismo pulmonar. Tenues áreas de opacidad en vidrio esmerilado en ambas bases no visibles en estudio realizado hace 2,5 horas, por lo que probablemente corresponden a fenómenos hipoventilatorios. Resto del estudio sin cambios.